HALLAZGOS:
Árbol traqueo-bronquial principal permeable. No identifico imágenes de condensación. Nódulo de 3 mm en el segmento lateral del lóbulo medio (imagen 170). Nódulo de 6 mm en el segmento lingular del lóbulo superior izquierdo (imagen 162). Los nódulos descritos no han variado, y no se observan nuevos nódulos. Superficies pleurales y pericardio sin alteraciones. Corazón de tamaño normal. Grandes vasos mediastínicos de trayecto y calibre normales. No se observa linfonodos mediastínicos aumentados de tamaño. Esqueleto torácico sin lesiones traumáticas ni infiltrativas evidentes.

IMPRESIÓN:
Nódulos pulmonares , estables.